DESCRIPCIÓN DE HALLAZGOS: Vía aérea central permeable. No se observan focos de condensación. Nódulo pulmonar de 4 mm en el segmento apical del lóbulo superior derecho y de 3 mm paracisural derecho que no han variado significativamente de tamaño. No se observa derrame pleural. Grandes vasos mediastínicos de calibre conservado, con placas de ateroma parcialmente calcificadas en aorta y tronco supraaórticos. Corazón de tamaño conservado. Calcificaciones en arterias coronarias. Algunos linfonodos mediastínicos menores de 10 mm, sin variaciones.
IMPRESIÓN DIAGNÓSTICA: Pequeños nódulos pulmonares derechos estables en tamaño. Ateromatosis cálcica aórtica, de tronco supraaórticos y de arterias coronarias.